Informe de TC de tórax
Hallazgos: Adecuado contraste de arteria pulmonar y ramas principales. No se observa defectos de llene sugerentes de trombos. El tronco de la arteria pulmonar mide 26 mm., con aumento de calibre de las ramas arteriales principales pulmonares. Corazón de tamaño aumentado, con una relación VD-VI mayor a 1. Calcificaciones en arterias coronarias. Aorta torácica de calibre conservado, con placas de ateroma parietales calcificadas y en tronco supraaórticos. Linfonodos mediastínicos paratraqueales inferiores izquierdos, subcarinales e hiliares bilaterales aumentados de tamaño hasta 16 mm. a nivel hiliar derecho. Signos de toracoplastía izquierda. Abundantes secreciones en el lumen de la tráquea, la que se encuentra permeable así como los bronquios fuentes. Condensación parcial del lóbulo inferior. Bandas densas pulmonares apicales bilaterales asociadas a fenómenos de retracción pulmonar, de aspecto cicatricial. Enfisema centro lobulillar y para sagital bilateral, mayor a derecha. Alteración de la atenuación pulmonar, con áreas de menor densidad y disminución de números de estructuras vasculares. Opacidad pulmonar focal en el lóbulo superior derecho de 8 mm. Engrosamiento del intersticio axial bilateral, especialmente en las regiones centrales. Leve derrame pleural izquierdo. Dispositivo marcapasos en pared torácica anterior derecha con electrodos con extremos en aurícula y ventrículos derechos. Calcificación lineal pleural basal izquierda.
Impresión diagnóstica: Examen sin evidencias de tromboembolismo pulmonar. Cardiomegalia con crecimiento de cavidades derechas. Ateromatosis cálcica aórtica, de troncos supraaórticos y de arterias coronarias. Pseudo-condensación del lóbulo inferior izquierdo. Leve derrame pleural izquierdo. Signos de toracoplastía a izquierda. Signos de bronquiolitis constrictiva. Cambios cicatriciales pulmonares bilaterales. Enfisema pulmonar.